TOMOGRAFÍA COMPUTADA DE TÓRAX

HALLAZGOS:
Tráquea y bronquios de calibre normal, permeables. Nódulos pulmonares bilaterales sólidos, la mayoría subpleurales, los mayores de 10 mm en relación a la cisura menor y en el segmento basal anterior del lóbulo inferior derecho, sin cambios. No se han agregado otras lesiones nodulares pulmonares ni áreas de condensación. Focos de esmerilado peribroncovasculares en el segmento basal anteromedial del lóbulo inferior izquierdo. Leve menor vidrio esmerilado difuso asociado a patrón de atenuación en mosaico pulmonar bilateral, de predominio a izquierda, sin atrapamiento aéreo significativo. No se observa derrame pleural. Corazón de tamaño normal. Arteria pulmonar de calibre conservado. Aorta de calibre normal. No se identifica adenopatías en mediastino ni axilares. Calcificación mamaria izquierda. No se identifica lesiones óseas destructivas. Disminución difusa de la densidad hepática, compatible con esteatosis.

IMPRESIÓN DIAGNÓSTICA:
Nódulos pulmonares bilaterales de naturaleza indeterminada, estables. Focos de vidrio esmerilado peribroncovasculares en el lóbulo inferior izquierdo, de aspecto inflamatorio. Signos de enfermedad pulmonar difusa no fibrosante, caracterizada por vidrio esmerilado difuso. Entre los diagnósticos diferenciales considerar neumonitis por hipersensibilidad subaguda.